TC de tórax
Descripción de hallazgos: Mínimo neumo mediastino y enfisema de partes blandas cervical derecho, sin colecciones evidentes a nivel para esofágico. No se observan linfonodos mediastínicos aumentados de tamaño. Traquea y bronquios principales permeables. Campos pulmonares bien expandidos. No hay evidencias de condensaciones, fenómenos hipoventilatorios en ambas bases. No se observa derrame pleural. Corazón de tamaño normal. Leve neumoperitoneo residual.
Impresión: Leve neumo mediastino asociado a escaso neumoperitoneo, probablemente como cambios post quirúrgicos recientes.